INFORME DE TC DE TÓRAX
HALLAZGOS: Adecuado contraste de la arteria pulmonar y sus ramas, no se observaron defectos de llenado compatibles con trombos. El tronco de la arteria pulmonar de calibre normal, mide 21 mm. Corazón de tamaño normal, no se observa derrame pericárdico. Aorta permeable y de calibre normal. No se observa adenopatías ni derrame pleural. Vía aérea principal permeable. No se observa focos de condensación ni nódulos de carácter sospechoso. Bandas atelectásicas en lóbulo superior derecho y lóbulo medio. Aumento difuso de tamaño de la glándula tiroides. Sin lesiones óseas de carácter agresivo. Cálculo calcificado en el lumen vesicular.
IMPRESIÓN: Sin evidencias de tromboembolismo pulmonar. Bocio difuso. Colelitiasis.